TC de tórax

Hallazgos:
Árbol traqueo bronquial principal permeable. No se observa focos de condensación. Engrosamiento del intersticio periférico en forma difusa, de mayor magnitud hacia las bases y leve engrosamiento del intersticio axial, compatible con edema. Se asocia a discretos focos de vidrio esmerilado parchados mayormente distribuidos hacia las bases. No se observan nódulos de aspecto sospechoso. Leve derrame pleural laminar bilateral. Grandes vasos mediastínicos de calibre normal. El tronco de la arteria pulmonar mide 25 mm. Placas de ateroma calcificadas en el cayado y aorta descendente, aisladas en la aorta ascendente. Cámaras cardíacas aumentadas de tamaño principalmente en las cavidades izquierdas. Gruesas calcificaciones en la válvula aórtica. No se observa derrame pericárdico. No se observan linfonodos mediastínicos aumentados de tamaño. Hernia hiatal por deslizamiento.

Impresión diagnóstica:
Valvulopatía aórtica Signos de edema pulmonar, asociado a cardiomegalia y leve derrame pleural bilateral. Ateromatosis aórtica y coronaria. Hernia hiatal.